Tomografía computada de tórax
Descripción de hallazgos: Árbol traqueo-bronquial principal permeable. Pulmones adecuadamente insuflados, sin imágenes de condensación ni nódulos sospechosos. Superficies pleurales y pericardio sin alteraciones. Corazón de tamaño normal. Grandes vasos mediastínicos de trayecto y calibre normales. No se observan linfonodos mediastínicos aumentados de tamaño. Cambios postquirúrgicos de mastectomía radical derecha. En el lecho quirúrgico se reconoce una colección líquida, parcialmente delimitada, que presenta realce periférico posterior a la administración de contraste endovenoso. Mide de 30 x 15 x 25 mm en sus ejes principales. En la región axilar derecha, inmediatamente posterior a los músculos pectorales se observa una colección ovalada, de similares características que mide 26 x 23 x 44 mm en sus ejes principales. Leves cambios degenerativos multisegmentarios la columna dorsal.
Impresión: Cambios postquirúrgicos de mastectomía radical derecha. Absceso en relación al lecho operatorio y el absceso de la región axilar profunda a derecha